Hallazgos:
Tráquea y vía aérea central permeable. No observo focos de condensación del parénquima pulmonar. Moderado derrame pleural izquierdo sin realce de las hojas pleurales. Atelectasia pasiva del lóbulo inferior izquierdo. Nódulo subpleural de 4 mm en el segmento apical del lóbulo superior derecho. Tenue aumento de la densidad del parénquima pulmonar en vidrio esmerilado. Tubo traqueal bien posicionado, leve cantidad de secreciones en la tráquea. No observo lesiones óseas sospechosas. No observo adenopatías mediastínicas ni masas. Corazón y vasos del mediastino de calibre y trayecto normales.

Impresión:
Moderado derrame pleural izquierdo con atelectasia pasiva de segmentos basales del lóbulo inferior asociada. Leve aumento de la densidad del parénquima pulmonar en vidrio esmerilado que puede corresponder a fenómenos de edema intersticial.